Informe de TC de tórax

Descripción de hallazgos:
Aorta adecuadamente contrastada, la aorta ascendente presenta calibre normal, mide 3.4 cm. En el arco aórtico y segmento proximal de la aorta descendente se observan dos endoprótesis. La aorta descendente, bajo la prótesis, esta dilatada hasta 5,2 cm, con una disección con falso lumen parcialmente trombosado en su segmento proximal, la disección se extiende hasta la bifurcación en iliacas. En relación a control previo no ha aumentado de diámetro el falso lumen, sin embargo presenta repermeabilización parcial aparentemente por avance retrogrado de la región distal a la prótesis. Se observan varios puntos de reentrada, el principal a nivel de las emergencias de las arterias renales. Las arterias mesentérica superior, tronco celíaco y arteria renal derecha nacen del lumen verdadero, y no presentan estenosis. La arteria renal izquierda se origina del lumen falso. Existe oclusión en la región proximal de la arteria subclavia izquierda, asociado a signos de disección de un segmento de 3 cm, sin variaciones respecto a examen previo. Arteria pulmonar de calibre normal, adecuadamente contrastada, no se observan defectos de llene sugerentes de tromboembolismo pulmonar. Corazón de forma y tamaño normal. No se observan adenopatías mediastínicas. Tráquea y bronquios principales permeables. No se observan focos de condensación ni masas pulmonares. No se observa derrame pleural.

Impresión:
Endoprotesis en arco aórtico y aorta descendente sin signos de complicación. Disección de aorta descendente con signos repermeabilización parcial del falso lumen distal a la prótesis.